Hallazgos:
Árbol traqueo-bronquial principal permeable. No se observan imágenes de condensación. Nódulo sólido de 3 mm en segmento lateral del lóbulo medio (imagen 195), sin cambios. Persisten las opacidades en vidrio esmerilado de distribución periférica y predominantemente en los lóbulos inferiores, algo mayor en base pulmonar izquierda. Se asocia la presencia de retículo subpleural bibasal, así como también bronquiectasias y bronquiolectasias por tracción de similar distribución. No se identifican elementos de panalización. Con respecto a estudio previo, se observa discreta progresión de la opacidad en vidrio esmerilado particularmente en la base del pulmón derecho y haciéndose algo más evidente en la língula y lóbulo medio La estimación visual del compromiso parenquimatoso pulmonar impresiona mayor al 20%. No se observa derrame pleural. Engrosamiento pleural apical derecho, sin cambios. Mínima cantidad de líquido pericárdico. Corazón de tamaño normal. Grandes vasos mediastínicos de trayecto y calibre normales. En particular el tronco de la arteria pulmonar mide 20 mm. No se observan linfonodos mediastínicos aumentados de tamaño. Esqueleto torácico sin lesiones infiltrativas ni destructivas evidentes. Pequeña hernia hiatal. Glándula tiroides de aspecto heterogéneo.

Impresión:
Control de enfermedad pulmonar difusa con elementos de fibrosis, con patrón sugerente de NSIP y que comparativamente a estudio previo muestra discreta progresión del vidrio esmerilado. La estimación visual del compromiso pulmonar impresiona mayor del 20%. Pequeña hernia hiatal.